Tomografía computada de tórax

Descripción de hallazgos:
Tráquea y bronquios principales permeables. En el parénquima pulmonar no se observan nódulos. Bandas atelectásicas basales izquierdas. Grandes vasos de configuración y calibre normal. Corazón de tamaño conservado. No se observan linfonodos hiliares o mediastínicos aumentados de tamaño. Fractura patológica de T12 asociado a aumento de partes blandas que compromete el canal raquídeo.

Impresión diagnóstica:
Examen negativo para diseminación secundaria intratorácica. Fractura patológica de T12.